Descripción de hallazgos:
Árbol traqueo-bronquial principal permeable, con secreciones traqueales y algunas imágenes de impactación mucosa periféricas. Pulmones sin imágenes de condensación. Nódulos pulmonares sólidos bilaterales, sin cambios significativos. El nódulo de mayor tamaño, polilobulado, de 8 mm del lóbulo medio tampoco ha variado (imagen 204). No han aparecido nuevos nódulos. Mínimo enfisema centrolobulillar. Ascenso del hemidiafragma izquierdo. Pericardio sin alteraciones. No se observa derrame pleural. Corazón de leve mayor tamaño a expensas de la aurícula izquierda. Placas de ateroma parcialmente calcificadas aortocoronarias, algunas de ellas de superficie irregular. No se observa linfonodos mediastínicos aumentados de tamaño. Esqueleto torácico sin lesiones infiltrativas evidentes. Secuelas de fracturas costales izquierdas sin cambios. Leve disminución de altura anterior de cuerpos vertebrales dorsales medios. Catéter de quimioterapia pectoral derecho, con catéter cuyo extremo distal se ubica en la vena cava superior.

Impresión:
Control de nódulos pulmonares inespecíficos, sin cambios. Ateromatosis aortocoronaria.